Descripción de hallazgos:
Se compararon los nódulos ubicados en los siguientes segmentos: SEGMENTO ACTUAL (mm) 22 DE JULIO (mm) Apical del LSD 22 22 Lateral del lóbulo medio 9 8 Superior del LID 9 8 Apico posterior del LSI 11 7 Antero-medial del LII 6 5 No se observa la aparición de nuevos nódulos. Tráquea y bronquios permeables. Grandes vasos de configuración y calibre conservado. Corazón de tamaño normal. Linfonodos mediastínicos sin alteración. Catéter de quimioterapia con extremo en vena cava superior.

Impresión:
Leve aumento de tamaño en nódulos pulmonares al comparar con estudio previo.